HALLAZGOS: Vía aérea principal permeable, secreciones en el lumen de la tráquea. Engrosamiento difuso de las paredes bronquiales. Enfisema pulmonar paraseptal leve aunque de mayor cuantía que en examen previo. Bandas atelectásicas bibasales. Densidades micronodulares mal definidas periféricas en los lóbulos superiores. Tenue aumento de la densidad del parénquima pulmonar en la periferia de los lóbulos inferiores, estaba presente en examen anterior. focal en vidrio esmerilado peribroncovascular en el segmento basal posterior del lóbulo inferior derecho, de menor tamaño. Ha aparecido una opacidad pulmonar focal sólida peribroncovascular en el segmento superior del lóbulo inferior derecho, de márgenes algo espiculados, mide aproximadamente 11 mm en su eje mayor (imagen 172). Grandes vasos mediastínicos permeables y de calibre normal, placas de ateroma calcificadas y no calcificadas en la aorta. Corazón de tamaño normal, extensas calcificaciones coronarias, no se observa derrame pericárdico. No se identificaron adenopatías. Sin lesiones óseas de carácter agresivo. Fractura no desplazada con signos de consolidación inicial del 10º arco costal posterior derecho.
IMPRESIÓN: Opacidad nodular focal del lóbulo inferior derecho, de naturaleza indeterminada, pudiera ser de origen neoplásico. Enfisema pulmonar, signos de bronquiolitis respiratoria y tenues cambios intersticiales en lóbulos inferiores, posiblemente relacionados con hábito tabáquico. Ateromatosis aortocoronaria. Fractura costal derecha.